INFORME DE TC DE TÓRAX

HALLAZGOS:
Examen con artefactos de movimiento respiratorio. Dilatación del tronco de la arteria pulmonar, que mide 31 mm. No se logra adecuada visualización de las arterias subsegmentarias del lóbulo inferior izquierdo. En el resto del árbol de la arteria pulmonar no se identifican imágenes compatibles con trombos. Ambos ventrículos de tamaño conservado, con relación VD/VI menor a 1. Aorta torácica trayecto y calibre conservado, con placas de ateroma parietales. Troncos supraaórticos permeables. Aterosclerosis coronaria. No se identifican adenopatías mediastínicas. Árbol tráqueo-bronquial principal permeable. Bandas atelectásicas subsegmentarias y en el lóbulo medio. No se identifica derrame pleural. No se identifica lesiones óseas torácicas destructivas.

IMPRESIÓN DIAGNÓSTICA:
Examen sin evidencias de tromboembolismo pulmonar en los segmentos evaluados. Leve dilatación del tronco de la arteria pulmonar. Bandas atelectásicas bibasales. Ateromatosis aortocoronaria.